TC de tórax

Hallazgos:
Examen técnicamente adecuado, con buena opacificación de aorta, arteria pulmonar y sus ramas. No se observan defectos de llene en el árbol arterial pulmonar compatibles con trombos. Tronco de la arteria pulmonar de 25 mm de diámetro. Cámaras cardíacas de tamaño conservado, con relación VD / VI menor a 1. Calcificación de 10 mm de longitud en trayecto de arteria coronaria descendente anterior. Aorta torácica de calibre y trayecto conservados, en todos sus segmentos, sin imágenes parietales hiperdensas ni flap de disección. Aorta ascendente mide 27 mm, arco aórtico mide 22 mm y aorta descendente mide 22 mm. Orígenes de troncos supraaórticos, tronco celiaco y arteria mesentérica superior permeables. No se observa linfonodos mediastínicos aumentados de tamaño. Superficies pleurales y pericardio sin alteraciones. No se observa derrame pleural ni pericárdico. Árbol tráqueo bronquial principal permeable. Opacidades en vidrio esmerilado peribroncovasculares, algunas confluentes en segmentos superior y basal posterior del lóbulo inferior izquierdo. Pequeña imagen quística pulmonar de 9 mm en el lóbulo inferior derecho, inespecífica. Esqueleto torácico sin lesiones destructivas.

Impresión diagnóstica:
Ateromatosis coronaria. Opacidades en vidrio esmerilado en lóbulo inferior izquierdo, que pueden estar en contexto de un proceso inflamatorio y menos probablemente de hemorragia alveolar.